Informe de TC de tórax
Hallazgos: Examen técnicamente adecuado, con buena opacificación de la arteria pulmonar y sus ramas. No se observan defectos de llene en las ramas de la arteria pulmonar compatibles con trombos. Tronco de la arteria pulmonar de 28 mm de diámetro. Corazón de tamaño conservado, con relación VD/VI < 1. Pericardio sin alteraciones. Grandes vasos mediastínicos sin alteraciones. No se observan linfonodos mediastínicos aumentados de tamaño. No se observa derrame pleural ni neumotórax. Tráquea y bronquios principales permeables. Pulmones adecuadamente insuflados, sin imágenes de condensación. Nódulo sólido subpleural de 6 mm lateral derecho (imagen 170). También se aprecia otro nódulo sólido subpleural de 9 mm en el segmento basal posterior izquierdo (imagen 247). Esqueleto torácico sin lesiones evidentes.
Impresión: Examen sin evidencia de tromboembolismo pulmonar. Nódulos pulmonares aislados de naturaleza indeterminada.